DESCRIPCIÓN DE HALLAZGOS:
Artefacto de movimiento y estudio en espiración, lo que limita su evaluación. Tráquea y bronquios principales permeables. Se ha instalado una cánula de traqueostomía con extremo distal a 59 mm de la carina. Mejor expansión pulmonar de ambos lóbulos inferiores, con reexpansión significativa de las atelectasias visualizadas previamente, persistiendo algunas finas bandas subsegmentarias en el segmento superior del lóbulo inferior derecho y basales posteriores bilateral. No se han agregado focos de condensación. Nódulos calcificados bibasales e imágenes hiperdensas posteriores del lóbulo inferior izquierdo sin cambios. Resolución del derrame pleural izquierdo. Corazón de tamaño normal, sin derrame pericárdico. Grandes vasos mediastínicos de trayecto y calibre habituales. Catéter venoso yugular derecho con extremo distal en aurícula derecha. Se identifica un defecto de llenado asociado a dilatación de la vena yugular interna derecha, compatible con trombo de 47 mm de extensión, cefálico al ingreso del catéter. Catéter venoso de inserción periférica derecho con extremo distal insinuado en vena braquiocefálica y central izquierdo en vena cava superior. Sonda enteral con extremo distal en el antro gástrico. No se observan linfonodos mediastínicos aumentados de tamaño. Resto sin cambios significativos.

IMPRESIÓN DIAGNÓSTICA:
Resolución del derrame pleural izquierdo. Reexpansión significativa de las atelectasias de lóbulos inferiores. Trombosis de aspecto agudo de la vena yugular interna derecha. Resto sin cambios significativos.